Informe de TC de tórax
Hallazgos: Examen técnicamente adecuado, con buena opacificación de la arteria pulmonar y sus ramas. Múltiples defectos de llene centrales, de aspecto agudo, que comprometen la arteria para el segmento anterior del lóbulo superior, lóbulo medio en sus ramas medial y lateral, la arteria interlobar y las arterias para los segmentos basales y superior del lóbulo inferior derecho. A izquierda se observa compromiso trombótico de la arteria lingular y para los segmentos basales del lóbulo inferior. Tronco de la arteria pulmonar de 26 mm de diámetro. Cámaras cardiacas de tamaño conservado, con relación VD/VI < 1. Defectos de llene centrales con aspecto de trombosis aguda del tronco venoso braquicefálico izquierdo, de la porción inferior de la vena yugular izquierda y de la subclavia ipsilateral en su porción proximal. Resto de grandes vasos mediastínicos sin alteraciones. No se observan linfonodos mediastínicos aumentados de tamaño. Superficies pleurales y pericardio sin alteraciones. Árbol traqueo-bronquial principal permeable. Atelectasias subsegmentarias bibasales. Foco de condensación y vidrio esmerilado en el segmento basal posterior del lóbulo inferior izquierdo. Múltiples imágenes nodulares bilaterales, algunas con morfología en árbol en brote, la mayor de ellas en el segmento lateral del lóbulo medio. Esqueleto torácico sin lesions sustitutivas.
Impresión diagnóstica: Tromboembolismo pulmonar bilateral, sin signos de sobrecarga ventricular actual. Trombosis de aspecto agudo de las porciones proximales de la vena subclavia izquierda, yugular y tronco venoso braquicefálico ipsilateral. Foco de condensación en el lóbulo inferior izquierdo. Múltiples lesiones nodulares pulmonares bilaterales que pueden corresponder a compromiso inflamatorio-infeccioso o a implantes secundarios.